TC DE TÓRAX

HALLAZGOS:
Artefacto por movimiento respiratorio. Árbol traqueo-bronquial principal permeable. Engrosamiento de la pared bronquial, asociado a algunas zonas de impactación mucosa en los segmentos basales de los lóbulos inferiores. Pulmones sin imágenes de condensación ni nódulos sospechosos. Cambios postquirurgicos sugerentes de cirugía de revascularización miocárdica. Superficies pleurales y pericardio sin alteraciones. Aumento de tamaño de la aurícula izquierda. Calcificaciones en arterias coronarias. Grandes vasos mediastínicos de trayecto y calibre normales. Ateromatosis aortica y de vasos supra-aorticos. No se observa linfonodos mediastínicos aumentados de tamaño. Linfonodo cervical inferior izquierdo de 12 mm, inespecífico. Esqueleto torácico sin lesiones traumáticas ni infiltrativas evidentes. Nódulos tiroideos hipodensos de hasta 6 mm.

IMPRESIÓN:
Ateromatosis aorto-coronaria y de vasos supraaorticos.